Tomografía computada de tórax
Hallazgos: Árbol traqueo-bronquial principal permeable. Campos pulmonares sin imágenes de condensación. Se identifica un nódulo sólido de 5mm de bordes irregulares en el segmento lateral del lóbulo medio (imagen 98) y otro subpleural de 4mm (imagen 107). Opacidades reticulares finas en zonas posteriores de ambos campos pulmonares, de predominio periférico. Superficies pleurales y pericardio sin alteraciones. Corazón de tamaño normal. Grandes vasos mediastínicos de trayecto y calibre normales. Ateromatosis mixta del arco aórtico. No se observan linfonodos mediastínicos aumentados de tamaño. Esqueleto torácico sin lesiones traumáticas ni infiltrativas evidentes. Espondilosis dorsal. Pequeña hernia hiatal por deslizamiento. El examen técnicamente adecuado, con buena opacificación de la arteria pulmonar y sus ramas. Se identifica un defecto de llene en la rama del lóbulo inferior derecho, con extensión a segmentos anterior, posterior y lateral compatibles con trombos. Tronco de la arteria pulmonar de 27 mm de diámetro. Cámaras cardiacas de tamaño conservado, con relación VD/VI menor a 1.
Impresión: Signos de de tromboembolismo pulmonar de ramas segmentarias del LID, sin signos de sobrecarga. Nódulos sólidos de aspecto indeterminado en el segmento lateral del lóbulo medio. Signos de enfermedad pulmonar intersticial difusa con elementos de fibrosis. Hernia hiatal por deslizamiento. Ateromatosis mixta del arco aórtico. Nota: se informa resultado a enfermera de servicio [NOMBRE].